INFORME DE TC DE TÓRAX
HALLAZGOS: Árbol traqueo bronquial principal permeable. Compromiso pulmonar difuso con pérdida de la arquitectura pulmonar, caracterizado por la presencia de opacidades reticulares, vidrio esmerilado, panalización con gradiente ápico-basal y bronquiectasias/bronquiolectasias por tracción. Al comparar con estudio anterior a mayor reticulado y vidrio esmerilado, sin embargo la insuflación pulmonar es menor que en el estudio anterior No se observa un aumento de los signos de fibrosis. No se han agregado focos de condensación. Leve enfisema paraseptal. Nódulos pulmonares bilaterales sin cambios significativos. No se observa derrame pleural. Pericardio sin alteraciones. Corazón de tamaño normal. Grandes vasos mediastínicos de trayecto y calibre normales. No se observan linfonodos mediastínicos mayores a 10 mm. Linfonodo subaortico de 9 mm. No se observan lesiones óseas infiltrativas ni destructivas. Espondilosis dorsal.
IMPRESIÓN: Enfermedad pulmonar difusa fibrosante con patrón consistente con UIP, con un leve aumento del vidrio esmerilado y reticulado al comparar con estudio anterior. Nódulos pulmonares bilaterales sin cambios.